Informe de TC de tórax
Antecedentes: Enfermedad pulmonar intersticial difusa, tromboembolismo pulmonar en tratamiento, se compara con exámenes previos, último de junio de 2019.
Hallazgos: Vía aérea principal permeable. Persiste enfermedad pulmonar difusa caracterizada por opacidades reticulares y vidrio esmerilado tanto peribroncovasculares como periféricas, sin gradiente cráneo caudal, con algunas bronquiectasias por tracción, sin panalización. Persiste masa central en el lóbulo inferior derecho, alargada, con centro hipodenso, de aproximadamente 37 mm, con calcificación puntiforme, conocida. No se observa derrame pleural. Broncocele del lóbulo inferior derecho y área de atrapamiento aéreo periférica en el mismo lóbulo, sin cambios. Grandes vasos mediastínicos de calibre conservado. Calcificaciones parietales aórticas. Marcado ascenso del hemidiafragma derecho. Corazón de tamaño normal, calcificaciones en arterias coronarias. No se observa derrame pericárdico. Linfonodos mediastínicos de tamaño normal. Sin lesiones óseas de carácter agresivo.
Impresión: Examen sin cambios significativos respecto a estudios previos.